Hallazgos:
Árbol traqueo-bronquial principal permeable. Atelectasia subsegmentaria basal izquierda. Escasas imágenes de enfisema. Opacidad en vidrio esmerilado en el segmento apicoposterior del lóbulo superior izquierdo, con leve retracción de la pleura. No se observa nódulos de aspecto sospechoso. Superficies pleurales sin alteraciones. Pericardio fino. Corazón de tamaño normal Grandes vasos mediastínicos de trayecto y calibre conservados. No se observa linfonodos mediastínicos aumentados de tamaño. No se observa lesiones óseas traumáticas ni infiltrativas. Cambios postquirúrgicos en la región cervical

Impresión diagnóstica:
Control de neoplasia tiroidea operada. Opacidad en vidrio esmerilado, en el lóbulo superior izquierdo inespecífica.